Informe de TC de tórax
Hallazgos: Árbol tráqueo-bronquial principal permeable. Grandes vasos mediastínicos de trayecto y calibre normales. Pulmones bien insuflados, sin sombras de condensación. En segmento lateral de lóbulo medio se observa un nódulo de 15 mm de diámetro máximo, de bordes bien definidos, que realza tras la administración de contraste, asociado a banda atelectásica. No se observa derrame pleural. Engrosamiento pleural nodular difuso bilateral, mayor a derecha. No se observa linfonodos mediastínicos aumentados de tamaño. Lesiones líticas en arcos costales derechos, quinto, séptimo y octavo, en estos dos últimos asociado a gran componente de partes blandas. Lesiones líticas en cuerpos vertebrales dorsales medios. A nivel T7 existe retropulsión de un fragmento óseo que contacta la médula espinal.
Impresión: Nódulo pulmonar derecho. Engrosamiento pleural nodular difuso bilateral y lesiones líticas compatibles con enfermedad metastásica.